Tomografía computada de tórax

Hallazgos:
Árbol traqueo bronquial principal permeable. Tubo traqueal a 30 mm de la carina. Algunas áreas de impactación mucosa hacia el lóbulo inferior derecho. Sin imágenes de condensación ni nódulos pulmonares sospechosos. Atelectasias bibasales de menor magnitud. Mínimo enfisema centrolobulillar y paraseptal de predominio en lóbulos superiores. Se ha resuelto el derrame pleural bilateral. Corazón de tamaño normal. Mínimo líquido pericárdico. Dilatación del tercio medio de la aorta descendente de hasta 37 mm, sin cambios significativos. El resto de los grandes vasos mediastínicos de calibre y trayecto normales. Extensas placas de ateroma calcificadas en la aorta y en arterias coronarias y troncos supraaórticos, sin cambios. No se observa adenopatías hiliares ni mediastínicas. Esqueleto torácico sin lesiones infiltrativas evidentes. Catéteres venosos centrales derecho e izquierdo con extremos distales en vena cava superior. Sonda enteral avanzada a abdomen.

Impresión:
Resolución del derrame pleural bilateral. Mínimo enfisema pulmonar. Aneurisma de aorta torácica descendente sin cambios significativos. Resto sin variaciones.